Descripción de hallazgos:
Extensos defectos de llenado, hipodensos, en ramas de la arteria pulmonar, bilateral, desde el aspecto distal de las ramas principales derecha e izquierda, observando que compromete todas las ramas lobares y casi todas las ramas segmentarias, con signos de sobrecarga derecha caracterizado por una relación VD/VI > 1 y rectificación del septo interventricular. Existen múltiples opacidades en patrón empedrado en los segmentos anteriores de ambos lóbulos superiores, el segmento medial del lóbulo medio y los segmentos basales de ambos lóbulos, de morfología triangular, con base subpleural. Tronco arteria pulmonar de calibre normal, mide 28 mm. Aorta torácica de calibre normal. Ateromatosis aortica calcificada Algunos nódulos sólidos bilaterales menores a 4 mm. A modo de ejemplo, hay uno en el segmento posterior del lóbulo superior derecho (imagen 99), inespecífico. Nódulos sólidos paracisurales de hasta 6 mm, inespecíficos. Linfonodos mediastínicos de tamaño normal. No se observa adenopatías axilares. Vía aérea principal permeable. No se observa derrame pleural. Esqueleto torácico sin lesiones destructivas. En abdomen es visible el compromiso neoplásico hepático ya conocido.

Impresión:
Extenso tromboembolismo pulmonar bilateral, con signos de sobrecarga ventricular derecha. Opacidades pulmonares bilaterales, pudieran corresponder a infartos pulmonares.